Informe de TC de tórax

Antecedentes clínicos:
Cáncer gástrico.

Descripción de hallazgos:
Tráquea y bronquios principales permeables . Pequeña traqueocele en relación a la pared posterolateral derecha de tráquea proximal. Estructuras vasculares mediastínicas de trayecto y calibre normal. No se observa linfonodos mediastínicos aumentados de tamaño. Corazón tamaño normal. Pericardio fino. No se observan nódulos pulmonares sospechosos.

Impresión:
Sin hallazgos sugerentes de diseminación intratorácica de su enfermedad de base